HALLAZGOS:
Tubo traqueal a 2,5 cm. de la carina. Moderado derrame pleural bilateral, mayor a derecha. Condensación en ambos lóbulos inferiores, asociado al derrame. En ambos pulmones se observan opacidades de relleno alveolar y en vidrio esmerilado que tienden a distribuirse en las regiones centrales con relativo respeto de la periferia pulmonar. En la región anterior estas alteraciones corresponden a vidrio esmerilado y en la región posterior y central más bien a condensación. En ambos pulmones se observan también algunos septos engrosados de contornos lisos. En el lóbulo superior derecho se identifica una pequeña lesión quística de 8 mm. de diámetro. Engrosamiento difuso de paredes bronquiales. Engrosamiento difuso de paredes bronquiales. En el territorio vascular pulmonar no se observan defectos de llene que sugieran tromboembolismo. El tronco de la arteria pulmonar mide 2,9 cm. Corazón aumentado de tamaño principalmente dependiente de ambas aurículas. Prótesis valvular mitral. En el mediastino se visualizan algunos linfonodos aumentados de tamaño, el mayor de ellos en situación paratraqueal de 1,8 cm. de diámetro mayor. Reflujo a la vena cava y vena suprahepáticas.

IMPRESIÓN:
Las alteraciones visualizadas en el parénquima son compatibles con edema pulmonar. Moderado derrame pleural mayor a derecha. Prótesis valvular. Corazón aumentado de tamaño especialmente las aurículas.